INFORME DE TC DE TÓRAX
DESCRIPCIÓN DE HALLAZGOS: Se logra adecuado contraste a nivel de arteria pulmonar y ramas segmentarias. No se observan defectos de llene sugerentes de trombos. Arteria pulmonar a nivel de la bifurcación de calibre normal. Mide 23 mm. Cámaras cardiacas de tamaño normal, sin desviación de septo y con relación VD/VI menor a 1. Árbol tráqueo-bronquial principal permeable. Grandes vasos mediastínicos de trayecto y calibre normal. Pulmones bien insuflados, condensacion que compromete segmento superior de lóbulo inferior y basal lateral y posterior de pulmón derecho. Y condensación en segmento ápicoposterior y lingula de pulmón izquierdo. Se observa leve derrame pleural. No se observa linfonodos mediastínicos aumentados de tamaño. Bazo aumentado de tamaño, mide hasta 14 cm. Escaso enfisema subcutaneo izquierdo.
IMPRESIÓN: Examen negativo para TEP Foco de condensación neumónica bilateral. Leve derrame pleural bilateral. Esplenomegalia. Escaso enfisema subcutaneo izquierdo.